TC DE TÓRAX
DESCRIPCIÓN DE HALLAZGOS: Arbol tráqueo-bronquial principal permeable. No se identifican focos de condensación. Nódulo pulmonar sólido ubicado en el segmento apical del lóbulo superior derecho en situación paratraqueal, el cual ha aumentado de tamaño respecto a estudios anteriores, actualmente mide 13 mm (el 2009 medía 3 mm, el 2005 11 mm). Se identifican otros nódulos pequeños menores de 3 mm bilaterales, sin cambios. No se observa derrame pleural. Pericardio sin alteraciones. Corazón de tamaño normal. Calcificaciones parietales de arterias coronarias y anillo valvular aórtico. Grandes vasos mediastínicos de trayecto y calibre normales. Ateromatosis cálcica de aorta torácica. Linfonodos mediastínicos sin cambios. Linfonodos axilares bilaterales sin cambios de hasta 12 mm. Esqueleto torácico sin lesiones traumáticas ni infiltrativas evidentes. Foco de enostosis de cuerpo vertebral de T7, sin cambios.
IMPRESIÓN: Nódulo pulmonar sólido del segmento apical del lóbulo superior derecho, de mayor tamaño respecto al estudio previo, de aspecto sospechoso. Pequeños nódulos pulmonares bilaterales, estables en tamaño. Ateromatosis aorto-coronaria.